TC de tórax

Descripción de hallazgos:
Se comparan con exámenes del 24 enero, persiste el derrame pleural bilateral, el cual a aumento levemente en lado izquierdo. Persiste también el neumotórax derecho y tubo de drenaje no ha cambiado de posición. Condensación basal izquierdo asociado al derrame. En el lóbulo superior derecho ha aparecido un foco de condensación de morfología nodular de 2,7 cm y un foco paracisural en este mismo lóbulo. Tubo traqueal bien situado. En el mediastino los grandes vasos tienen calibre. Corazón aumentado de tamaño a expensas principalmente de las cavidades derechas, vía venosa insinuada en aurícula. Linfonodos mediastínicos superiores aumentados de tamaño, de hasta 1,5 cm. También se observa adenopatías en la región infraclavicular y axilar, mayor a izquierda.

Impresión:
Derrame pleural bilateral que a izquierda ha aumentado levemente al comparar con estudio anterior. Neumotórax derecho sin variaciones significativas. Aparición de dos pequeños focos de condensación de morfología nodular en el lóbulo superior derecho. Adenopatías mediastínicas y axilares.